DESCRIPCIÓN DE HALLAZGOS:
Tráquea y bronquios principales permeables. Persisten los pequeños focos de condensación nodulares en el lóbulo medio y ambos lóbulos inferiores, aunque algunos han disminuido discretamente de tamaño (en lóbulo medio imagen 238). No se han agregado nuevos focos de condensación. Tenues densidades centrolobulillares bilaterales predominantemente en lóbulos superiores, sin cambios significativos. Grandes vasos mediastínicos de calibre y trayecto conservados. Leve dilatación de la vena ácigos. Se ha retirado la vía venosa central izquierda. Vena yugular izquierda previo a la confluencia de aspecto filiforme, sugerente de trombosis crónica. Defecto de llene hipodenso, engrosamiento parietal y aumento de atenuación del tejido peri vascular del tronco venoso braquiocefálico izquierdo. Además se han agregado adenopatías cervicales bajas izquierda de hasta 12 mm. No se observa derrame pleural. No se observa linfonodos mediastínicos aumentados de tamaño. Corazón de tamaño normal. Pericardio fino. Esqueleto torácico sin lesiones destructivas evidentes.

IMPRESIÓN:
Persisten los focos nodulares de condensación de aspecto inflamatorio infeccioso. Signos de trombosis del tronco braquiocefálico y vena yugular izquierda, agregándose cambios inflamatorios peri vasculares y adenopatías cervicales inferiores izquierdas de aspecto reactivo.